Tomografía computada de tórax
Descripción de hallazgos: Árbol traqueo-bronquial principal permeable. Pulmones hipoinsuflados. Engrosamiento intersticial interlobulillar y del intersticio peribroncovascular asociada a patrón en vidrio esmerilado bilateral. Nódulo de 9 mm en el segmento anterior de lóbulo superior derecho (imagen 8). No observo foco de condensación. Enfisema paraseptal en ambos ápices. Derrame pleural bilateral leve asociado a atelectasias bibasales. Pericardio sin alteraciones. Corazón de tamaño aumentado a expensas de la aurícula izquierda. Calcificación de velos valvulares aórticos y de arterias coronarias. Grandes vasos mediastínicos de trayecto normal. Ateromatosis aórtica y en los vasos supraaórticos. En particular, se aprecia placas ateromatosas cálcicas en la raíz aórtica y en aspecto posterior de la aorta ascendente. El tronco de la arteria pulmonar mide 31 mm. Adenopatías prevasculares, paratraqueal inferior derecha, paraaórticas, subaórticas y subcarinales de hasta de 14 mm, algunas con calcificaciones. Esqueleto torácico sin lesiones traumáticas ni infiltrativas evidentes.
Impresión: Signos tomográficos de edema pulmonar. Nódulo pulmonar del lóbulo superior derecho de naturaleza indeterminada. Derrame pleural bilateral leve. Enfisema pulmonar. Adenopatías mediastínicas. Cardiomegalia. Leve dilatación del tronco de la arteria pulmonar. Ateromatosis aórtica, coronaria y de vasos supraaórticos.